Hallazgos:
Árbol traqueo bronquial principal permeable. No se observa focos de condensación. Pequeñas áreas de vidrio esmerilado peribroncovasculares en el lóbulo medio. No se observa nódulos pulmonares. Superficies pleurales y pericardio sin alteraciones. Corazón de tamaño normal. Grandes vasos mediastínicos de trayecto y calibre normales. El tronco de la arteria pulmonar mide 24 mm. Ateromatosis cálcica del arco aórtico, origen de la subclavia izquierda, arterias coronarias y válvula aórtica. Catéter venoso subclavio izquierdo con extremo distal en vena innominada. Reservorio de quimioterapia en tejido celular subcutáneo pectoral izquierdo. No se observa linfonodos mediastínicos aumentados de tamaño. Múltiples lesiones óseas, predominantemente blásticas, que comprometen los cuerpos vertebrales, escápulas, arcos costales, esternón y cabeza humeral derecha. Acuñamiento del cuerpo vertebral T9 y erosiones de las plataformas vertebrales inferiores de los cuerpos vertebrales T10 y T11, sin cambios significativos.

Impresión:
Pequeñas áreas de vidrio esmerilado en el LM, que pueden ser de origen inflamatorio. Extenso compromiso óseo metastásico torácico, sin cambios significativos respecto a estudio previo.